TC de tórax

Hallazgos:
Raíz aórtica, aorta ascendente y arco aórtico de trayecto y calibre normales. Dilatación de la aorta descendente, con imagen en semiluna espontáneamente densa en su pared (desde el origen de la arteria subclavia izquierda), compatible con hematoma intramural. El diámetro máximo de la aorta descendente es de aproximadamente 44 mm, con un espesor de 14 mm del hematoma intramural. El hematoma se extiende distal a la bifurcación de las arterias ilíacas. En aorta descendente proximal y porcion retrocrural presenta pequeñas lagunas de medio de contraste en su espesor que corresponden a pseudoaneurismas de ramas viscerales. Imágenes similares se observa en aorta abdominal. El tronco celíaco, arteria mesentérica superior y arterias renales se observan permeables. Aneurisma de ambas arterias ilíacas, la izquierda con diámetro de 32 mm y la derecha de 25 mm. Escasas placas calcificadas en arco aórtico y aorta abdominal. Derrame pleural laminar bilateral, sin características sugerentes de hemotórax. Bandas atelectásicas subsegmentarias en las bases pulmonares y en el pulmón adyacente a la aorta descendente dilatada.

Impresión:
Hematoma aórtico intramural tipo B, sin evidencias de complicación. Aneurisma de arterias ilíacas primitivas.